Hallazgos:
Aorta torácica de calibre y trayecto conservados en todos sus segmentos. No se observan signos de disección, aneurisma ni úlceras penetrantes. Tronco de la arteria pulmonar de 30 mm de diámetro. Grandes vasos mediastínicos sin alteraciones. No se observan linfonodos mediastínicos aumentados de tamaño. Superficies pleurales y pericardio sin alteraciones. Árbol traqueo-bronquial principal permeable. Tubo endotraqueal a 32 mm de la carina. Pulmones adecuadamente insuflados, presenta focos de condensación y atelectasia bibasales. No se observan nódulos pulmonares mayores de 3 mm. Quistes renales de hasta 26 mm a derecha.

Impresión:
Examen sin evidencias de enfermedad aortica aguda. Condensación y atelectasia bibasales. Quistes renales derechos.